INFORME DE TC DE TÓRAX

HALLAZGOS:
Tráquea y bronquios principales permeables. Nódulo sólido de bordes lisos del segmento basal anteromedial del lóbulo inferior izquierdo, de similar tamaño y características (7 mm) que en estudio previo y desde 2018. No se observan focos de condensación. No se observa derrame pleural ni pericárdico. Corazón de tamaño normal. Grandes vasos mediastínicos permeables y de calibre conservado. Ateromatosis calcificada aórtica y coronarias. No se observan linfonodos mediastínicos aumentados de tamaño. No se observan lesiones óseas traumáticas ni destructivas. Catéter central derecho con extremo distal en vena cava superior.

IMPRESIÓN:
Nódulo sólido en el lóbulo inferior izquierdo, estable. Ateromatosis aortocoronaria.